Tomografía computada de tórax
Hallazgos: Árbol traqueobronquial principal permeable. Discreto engrosamiento las paredes bronquiales y leve dilatación bronquiolar en el lóbulo inferior izquierdo. Bandas atelectásicas bibasales. Cisura accesoria incompleta en el lóbulo inferior derecho. No se observa imagen de condensación. Nódulos sólidos de 5 mm en el segmento basal lateral del lóbulo inferior derecho (imagen 196), subpleural de 4 mm en el segmento basal posterior del lóbulo inferior derecho (imagen 216) y de 4 mm en el segmento basal anteromedial del lóbulo inferior izquierdo (imagen 160) sin cambios respecto a estudio previo. Leve enfisema pulmonar paraseptal y trazas de enfisema centroacinar. Superficie pleural y pericardio sin alteraciones. Grandes vasos mediastínicos de calibre trayecto normales. Ateromatosis cálcica de la aorta y vasos coronarios, con placas hipodensas ulceradas en la aorta descendente. Corazón de tamaño normal. Calcificación del anillo mitral. No se observa linfonodos mediastínicos ni hiliares aumentadas de tamaño. Acuñamiento del cuerpo vertebral T6. Nódulo hipodenso tiroideo izquierdo de 16 mm.
Impresión: Muy pequeños nódulos pulmonares bilaterales de naturaleza indeterminada, sin cambios. Ateromatosis cálcica de la aorta y vasos coronarios, con placas ulceradas en aorta descendente. Nódulo tiroideo izquierdo. Fractura vertebral de T6.